TC de tórax
Descripción de hallazgos: Tubo traqueal a 17 mm de la carina. Contenido traqueal en tercio distal y bronquio fuente derecho con aspecto de secreciones mucosas. Fractura de los arcos costales anteriores de la 4°, 5° y 6° costilla derecha y 3° a 5° izquierda. No se observa neumotórax. Pulmones adecuadamente insuflados. Condensaciones bibasales. Superficies pleurales y pericardio sin alteraciones. Corazón de tamaño normal. Grandes vasos mediastínicos de trayecto y calibre normales. No se observan linfonodos mediastínicos aumentados de tamaño.
Impresión: Fracturas costales. Condensaciones bibasales mayor a izquierda.